INFORME DE TC DE TÓRAX

HALLAZGOS:
Árbol tráqueo-bronquial principal permeable. Grandes vasos mediastínicos de trayecto y calibre normales. La aorta ascendente mide 35 mm, y su porción descendente alcanza 28 mm. Calcificaciones parietales aorticas. Tronco de arteria pulmonar mide 22 mm. Pulmones bien insuflados, sin imágenes de condensación ni nódulos. No se observa derrame pleural. No se observa linfonodos mediastínicos aumentados de tamaño. Corazón de tamaño normal. Sonda enteral, con extremo distal en estomago. Pequeña hernia de Bochdalek izquierda con contenido adiposo.

IMPRESIÓN:
Examen sin hallazgos sugerentes de compromiso secundario toráxico. Aterosclerosis aortica.